TC DE TÓRAX

HALLAZGOS:
Examen técnicamente adecuado, con buena opacificación de la arteria pulmonar y sus ramas. No se observa defectos de llene en el árbol arterial pulmonar compatibles con trombos. Tronco de la arteria pulmonar de 25 mm de diámetro. Cámaras cardiacas de tamaño conservado, con relación VD/VI < 1. Restantes vasos mediastínicos sin alteraciones. Leve dilatación de arterias bronquiales hasta 2 mm. Moderado derrame pleural bilateral algo mayor a izquierda, con atelectasias de los segmentos basales del lóbulo inferior izquierdo y atelectasia parcial del lóbulo inferior izquierdo y opacidades en vidrio esmerilado en el segmento superior del mismo lóbulo. Leve derrame pericárdico. Árbol traqueo-bronquial principal permeable. No se observa nódulos sospechosos. No se observa linfonodos mediastínicos ni hiliares aumentados de tamaño. Adenopatía axilar izquierda de 29 mm de eje mayor, de mayor tamaño que en estudio previo. Lesión osteolítica en plataforma inferior de T9, de bordes escleróticos, con esclerosis del cuerpo vertebral y lesión esclerótica del cuerpo vertebral de L1, persisten sin cambios. Reservorio de quimioterapia pectoral derecho, con extremo distal del catéter en la vena cava superior. Sonda de alimentación enteral con extremo distal en situación infradiafragmática. Nódulos de densidad tejido adiposo ovaladas bien delimitados de 21 y 15 mm en la región mamaria derecha, posiblemente lipomas.

IMPRESIÓN:
Examen sin evidencias de tromboembolismo pulmonar. Derrame pleural bilateral moderado, asociada a atelectasias en lóbulos inferiores. Leve derrame pericárdico. Adenopatía axilar izquierda, de mayor tamaño.